Hallazgos:
Vía aérea principal permeable. Atelectasia parcial del lóbulo superior derecho. Disminución de volumen del LSD de aspecto cicatricial, que compromete el segmento anterior. En este mismo lóbulo se observan numerosos nódulos pulmonares centrolobulillares, algunos calcificados y otros con distribución en árbol en brote y en menor cantidad en el lóbulo inferior derecho. No se observa focos de condensación. Tenues densidades nodulares periféricas pulmonares bilaterales. No se observa derrame pleural ni neumotórax. Engrosamientos pleurales nodulares bilaterales, a izquierda con calcificaciones, con compromiso de la pleura diafragmática. Aorta ascendente aumentada de calibre, mide aproximadamente 42 mm. Tronco de la arteria pulmonar de calibre conservado. Corazón de tamaño normal. Calcificaciones en arterias coronarias. Linfonodos mediastínicos e hiliares de tamaño normal. Lesiones focales hipodensas hepáticas de hasta 18 mm de aspecto quístico. Nódulos suprarrenales bilaterales con densidad de aproximadamente 6 UH compatibles con adenomas. Aumento de tamaño de las pelvis renales, que corresponden a quistes parapiélicos según RM de riñón de octubre de 2012.

Impresión diagnóstica:
Cambios cicatriciales en el lóbulo superior derecho, posiblemente secuelas de TBC. Numerosos pequeños nódulos en el lóbulo superior derecho, algunos con morfología de árbol en brote, que plantea la posibilidad de una reactivación. Signos de enfermedad pleural relacionada al asbesto. Dilatación de aorta ascendente. Ateromatosis cálcica de arterias coronarias. Nódulos suprarrenales bilaterales compatibles con adenomas.